Informe de TC de tórax
Hallazgos: Árbol traqueo bronquial principal permeable. Parénquima pulmonar de estructura conservada, sin focos de condensación. No se observa nodulos pulmonares mayores de 3 mm. Superficies pleurales sin alteraciones. Grandes vasos mediastínicos de calibre normal. Corazón de tamaño normal. Pericardio sin alteraciones. No se observan linfonodos mediastínicos mayores a 10 mm en el eje menor. Esqueleto torácico sin alteraciones. Higado con densidad disminuida. Quiste renal izquierdo
Impresión: Esteatosis hepatica difusa. Quiste renal izquierdo.